TOMOGRAFÍA COMPUTADA DE TÓRAX
HALLAZGOS: Múltiples nódulos sólidos bilaterales, con distribución al azar, compatibles con metástasis, con compromiso de todos los segmentos pulmonares, el de mayor tamaño ubicado en el segmento lateral del lóbulo medio, mide 31 mm y engloba y estenosa el bronquio para dicho segmento (imagen 166). Sin embargo del árbol traqueo-bronquial principal se identifican permeable. En el lóbulo inferior izquierdo en nódulo de mayor tamaño mide 27 mm (imagen 183). No se aprecian imágenes de condensación. Superficies pleurales y pericardio sin alteraciones. Corazón de tamaño normal. Grandes vasos mediastínicos sin alteraciones. No se observan linfonodos mediastínicos aumentados de tamaño. Esqueleto torácico sin lesiones óseas traumáticas ni destructivas evidentes. Reservorio de quimioterapia yugular derecho con extremo distal insinuado la aurícula derecha.
IMPRESIÓN: Control de neoplasia de parótida. Numerosos pulmonares bilaterales compatibles con metástasis.